TC DE TÓRAX
DESCRIPCIÓN DE HALLAZGOS: Árbol traqueo-bronquial principal permeable. No se observan focos de condensación ni nódulos sospechosos. Retículo intralobulillar fino de distribución predominante periférica y subpleural, bilateral y algo asimétrica mayor a derecha y hacia las bases, asociado a algunas bronquiectasias y bronquiolectasias por tracción y opacidades en vidrio esmerilado de similar distribución. Superficies pleurales sin alteraciones. No se observa derrame pericárdico. Corazón de tamaño normal. Calcificaciones en arterias coronarias. Dilatación de la aorta ascendente con un calibre de hasta 47 mm, con algunas calcificaciones parietales. Pequeñas calcificaciones en el plano valvular aórtico. Calibre de la arteria pulmonar de 32 mm. Algunas placas ateromatosas calcificadas en vasos supraaórticos. No se observan linfonodos mediastínicos mayores de 10 mm. Esqueleto torácico sin lesiones traumáticas ni destructivas. Cambios degenerativos multisegmentarios de la columna dorsal. Pequeña hernia hiatal por deslizamiento. En segmentos visualizados del abdomen se identifica una pequeña imagen hipodensa hepática de 9 mm, posiblemente quística y signos de nefropatía crónica.
IMPRESIÓN: Signos de enfermedad pulmonar difusa con algunos elementos de fibrosis (bronquiectasias), con patrón de posible UIP. Leve dilatación del tronco la arteria pulmonar que puede reflejar algún grado de hipertensión pulmonar. Dilatación de aorta ascendente. Ateromatosis aortocoronaria y de vasos supraaórticos. Pequeña hernia hiatal.